Hallazgos:
Vía aérea principal permeable. No se observa imágenes de condensación. No se observa derrame pleural ni neumotórax. Grandes vasos mediastínicos de trayecto y calibre normales. Corazón de tamaño normal. Linfonodos mediastínicos de tamaño normal. Imágenes escleróticas en cuerpos vertebrales y 8 costilla derecha, con aspecto de focos de enostosis.

Impresión:
Imágenes escleróticas óseas vertebrales y costal derecha, que con mayor probablidad corresponden a focos de enostosis.